Informe de TC de tórax

Descripción de hallazgos:
Vía aérea principal permeable. No se observa focos de condensación. Persiste la alteración difusa de la estructura del parénquima pulmonar, con opacidades reticulares finas, engrosamiento septal y densidades micronodulares, sin variaciones significativas respecto a examen previo. El nódulo pulmonar sólido de márgenes espiculados de mayor tamaño ubicado en el segmento basal anteromedial del lóbulo inferior izquierdo ha aumentado levemente de tamaño, actualmente mide 17 x 17 mm (previamente medía 16 x 15 mm). Los restantes nódulos pulmonares no muestran variaciones significativas de tamaño. No se observa derrame pleural. Grandes vasos mediastínicos de calibre y trayecto normales. Corazón de tamaño conservado. Linfonodos mediastínicos menores de 10 mm. Reservorio en pared torácica anterior izquierda. Esqueleto torácico sin lesiones destructivas.

Impresión diagnóstica:
Control de neoplasia pulmonar diseminada, con leve aumento de tamaño del nódulo principal del lóbulo inferior izquierdo.